TC de tórax
Hallazgos: Tráquea y bronquios centrales permeables. Enfisema pulmonar severo de distribución preferente centro lobulillar y predominio en lóbulos superiores. Opacidad periférica en el segmento antero-medial del lóbulo inferior izquierdo, de forma irregular límites espiculados, mide aproximadamente 3 cm., se acompaña de aumento de la densidad en vidrio esmerilado de todo el segmento mencionado. No se demuestra derrame pleural ni pericárdico. Aorta y arteria pulmonar de calibre normal. Calcificaciones aórticas y coronarias. El corazón es de tamaño global conservado, pero con una dilatación aneurismática antero septo apical con calcificación compatible con un aneurisma. No hay derrame ni calcificación del pericardio. No hay adenopatías mediastínicas. No hay derrame pleural.
Impresión: Opacidad periférica del lóbulo inferior izquierdo, sugiere foco neumónico. Se sugiere controlar con tomografía computada en 6 a 8 semanas. Enfisema pulmonar severo. Ateromatosis aorto-coronaria, infarto secuelado antero-septo apical con un aneurisma ventricular.